Tomografía computada de tórax

Hallazgos:
Adecuado contraste de la arteria pulmonar y sus ramas, no se observa defectos de llenado que sugieran trombos. Dilatación del tronco de la arteria pulmonar, mide 32 mm. Aorta torácica de calibre normal. Corazón con dilatación de las cavidades derechas, que prácticamente comprimen las cavidades izquierdas. No se observa derrame pericárdico. Calcificaciones coronarias. Tampoco se observaron adenopatías ni derrame pleural. Vía aérea principal permeable, con dilatación de la tráquea y bronquios principales. Extensa fibrosis pulmonar caracterizada por panal y bronquiectasias por tracción que sólo respetan parte de los lóbulos superiores. No se observa focos de condensación ni nódulos de carácter sospechoso. Sin lesiones óseas de carácter agresivo. Sobredistensión por gas de las asas visibles de colon e intestino delgado.

Impresión diagnóstica:
Sin evidencias de tromboembolismo pulmonar. Fibrosis pulmonar avanzada. Signos de hipertensión pulmonar.